Tomografía computada de tórax
Descripción de hallazgos: Árbol tráqueo bronquial principal permeable. Pulmones adecuadamente insuflados, sin imágenes de condensación ni nódulos. Superficies pleurales y pericardio sin alteraciones. Corazón de tamaño normal. Grandes vasos mediastínicos de trayecto y calibre normales. No se observan linfonodos mediastínicos aumentados de tamaño. Esqueleto torácico sin lesiones traumáticas ni infiltrativas evidentes. En relación al octavo cartílago costal izquierdo, superior y anterior a este, se observa una pequeña imagen densa lineal de 6 mm de diámetro mayor, que impresiona no contactar el peritoneo.
Impresión diagnóstica: Cuerpo extraño denso en relación al octavo cartílago costal izquierdo.